INFORME DE TC DE TÓRAX

DESCRIPCIÓN DE HALLAZGOS:
Patrón micronodular difuso, asociado a aumento de grosor del intersticio axial y periférico en los lóbulos inferiores. Opacidad nodular de contorno irregular en el lobulo inferior izquierdo de aproximadamente 2,8 cm de diámetro. No se observa linfonodos mediastínicos aumentados de tamaño. Lesiones líticas en varios cuerpos vertebrales y elementos posteriores. Derrame pericardico importante. Imágenes de atelectasia pasiva en el lobulo inferior izquierdo por compresión del corazón aumentado de tamaño. Derrame pleural izquierdo laminar.